Hallazgos:
Examen limitado por artefacto de movimiento respiratorio hacia las bases. Árbol traqueobronquial principal permeable. Escasas secreciones en tráquea. La fístula tráqueo-cutánea descrita en examen previo se observa casi completamente cerrada. Impactaciones mucosas de la vía aérea distal, con tenues áreas de atenuación en vidrio esmerilado y de relleno alveolar periférico en el lóbulo medio, de leve mayor cuantía que en examen previo. Bronquiolectasias por tracción asociadas a áreas de retículo intralobulillar apicales bilaterales, de aspecto post actínico, sin cambios. Atelectasia subsegmentaria basal posterior derecha. Nódulo cisural derecho de 6 mm (imagen 167) y nódulo calcificado de 3 mm en el segmento ápico posterior del lóbulo superior izquierdo, sin cambios. No se observa derrame pleural. Corazón de tamaño normal. Grandes vasos mediastínicos de trayecto y calibre normales, permeables. Placas de ateroma mixtas parietales aórticas, principalmente en el arco y en el origen de la arteria subclavia izquierda. Reservorio de quimioterapia en región pectoral derecha con extremo distal en vena cava superior. No se observa linfonodos mediastínicos aumentados de tamaño. Disminución de altura del cuerpo vertebral T7 compatible con fractura por aplastamiento, sin cambios.

Impresión diagnóstica:
Los hallazgos descritos en el lóbulo medio puede ser origen inflamatorio - infeccioso. Cambios post actínicos en ápices pulmonares. Ateromatosis aórtica y de troncos supraaórticos. Fractura del cuerpo vertebral T7, sin cambios.